TOMOGRAFÍA COMPUTADA DE TÓRAX

DESCRIPCIÓN DE HALLAZGOS:
Árbol traqueo-bronquial permeable. Nódulos pulmonares sólidos bilaterales conocidos, sin cambios con respecto estudio previo. No se han agregado nuevas lesiones pulmonares. No se identifica derrame pleural. Corazón de tamaño normal. Pericardio sin alteraciones. Grandes vasos mediastínicos de trayecto y calibre normal. Aorta torácica con algunas calcificaciones parietales. No se observan linfonodos mediastínicos aumentados de tamaño. No se observan lesiones óseas de aspecto agresivo. Reservorio de quimioterapia pectoral derecho, con extremo distal de catéter en vena cava superior.

IMPRESIÓN DIAGNÓSTICA:
Nódulos pulmonares sólidos bilaterales conocidos, sin cambios con respecto estudio previo. Leve ateromatosis aórtica.